INFORME DE TC DE TÓRAX
HALLAZGOS: Árbol traqueo-bronquial principal permeable. Bronquiectasias cilíndricas de predominio en ambas bases pulmonares. Pulmones adecuadamente insuflados, con leves opacidades reticulares apicales de tipo secuelar. Opacidad de relleno alveolar y vidrio esmerilado subpleural en la cara posterior del lóbulo inferior derecho, con broncograma aereo, con leve dilatación bronquial asociada, mide 25 mm. Nódulo parcialmente calcificado en segmento ápico posterior del pulmón izquierdo, mide 7,6 mm de diámetro mayor. Pequeño engrosamiento pleural calcificado antero-lateral derecho, mide 4,5 mm, de aspecto residual. Pericardio sin alteraciones. Corazón de tamaño normal. Grandes vasos mediastínicos de trayecto y calibre normales. Placas marginales de ateroma calcificado en arco aórtico y nacimiento de la carótida común izquierda. No se observan linfonodos mediastínicos aumentados de tamaño. Esqueleto torácico sin lesiones traumáticas ni infiltrativas evidentes.
IMPRESIÓN DIAGNÓSTICA: Bronquiectasias cilíndricas bibasales. Opacidad subpleural de relleno alveolar basal derecha, inespecífica, posiblemente inflamatoria-infecciosa. Ateromatosis aórtica.